TC DE TÓRAX
HALLAZGOS: Árbol traqueo-bronquial principal permeable, con extremo distal del tubo traqueal a nivel de la carina. Han aparecido múltiples focos de condensación en los segmentos posterior del lóbulo superior derecho, superior y basales lateral y posterior del lóbulo inferior derecho, en el apicoposterior de lóbulo superior izquierdo y el de mayor extensión que compromete casi por completo el lóbulo inferior izquierdo, acompañado de difusas opacidades en vidrio esmerilado peribroncovasculares bilaterales que se extienden hasta la periferia. No se observa nódulos sospechosos. Leve a moderado derrame pleural bilateral, de discreta mayor cuantía respecto a estudio previo. Superficie pericárdica sin alteraciones. Corazón de tamaño normal. El tronco de la arteria pulmonar mide 28 mm. Grandes vasos mediastínicos de trayecto y calibre conservados. Catéter venoso central yugular derecho con extremo distal en vena cava superior. Sonda de alimentación con extremo distal en fondo gástrico. No se observa adenopatías ni lesiones óseas.
IMPRESIÓN: Aparición de múltiples focos de relleno alveolar y vidrio esmerilado, el mayor de ellos en el lóbulo inferior izquierdo, que pueden ser de origen inflamatorio - infeccioso o estar en contexto de distress respiratorio. Derrame pleural bilateral. Tubo traqueal en posición baja. Resto sin cambios.